HALLAZGOS:
Examen técnicamente adecuado, con buena opacificación de la arteria pulmonar y sus ramas. No se observan defectos de llene en el árbol arterial pulmonar compatible con trombos. Destaca marcada disminución de calibre de las arterias para el segmento basal posterior y, en menor medida, para el segmento basal lateral del lóbulo inferior izquierdo. Tronco de la arteria pulmonar de 23 mm. Cámaras cardíacas de tamaño conservado con relación ventrículo derecho - ventrículo izquierdo menor a uno. Calcificaciones en arterias coronarias. Aorta de calibre normal. No se observa linfonodos mediastínicos aumentados de tamaño. Superficies pleurales y pericardio sin alteraciones. Árbol traqueobronquial principal permeable. Leve engrosamiento bilateral de las paredes bronquiales. Atelectasias subsegmentarias basales mayores a izquierda. Pequeña imagen quística de 6 mm en el segmento posterior del lóbulo superior derecho. Nódulos pulmonares sólidos de 4 mm en segmento anterior del lóbulo superior derecho (imagen 125), de 6 mm en el segmento medial del lóbulo medio (imagen 192, no presente en estudio previo) y de 3 mm en segmento anterior del lóbulo superior izquierdo (imagen 112). Nódulo en vidrio esmerilado en el segmento superior del lóbulo inferior derecho de 4 mm (imagen 146). No se observa focos de condensación. Esqueleto torácico sin lesiones.

IMPRESIÓN:
Signos de TEP crónico basal en lóbulo inferior izquierdo. Nódulos pulmonares bilaterales, de naturaleza indeterminada. Ateromatosis coronaria.